TC DE TÓRAX
HALLAZGOS: Tráquea y bronquios principales permeables. Escasas secreciones en el tercio superior traqueal. Traqueocele de 6 mm posterolateral derecho en el tercio superior. Pequeña impactación mucosa en el segmento superior del lóbulo inferior derecho. Bronquiectasia cilíndrica aislada en el mismo segmento. No se observa focos de condensación. Nódulo sólido de 2 mm en el segmento lateral de lóbulo medio (imagen 231). Otro nódulo sólido de 2 mm en el segmento apical del lóbulo superior derecho (imagen 118). No se observa derrame pleural. Vasos mediastínicos de trayecto y calibre habitual. Ateromatosis aortocoronaria. Corazón de tamaño normal. Sin derrame pericárdico. No se observa linfonodos mediastínicos mayores a 10 mm. Pequeños linfonodos epipericárdicos de hasta 6 mm. Pequeña hernia hiatal por deslizamiento. Estructura ósea sin lesiones de aspecto agresivo. Cambios degenerativos de la columna cervical. En las porciones visibles del abdomen se identifica cirrosis hepática, adenopatías del ligamento gastro duodenal y del hilio hepático de hasta 22 mm y colecistolitiasis.
IMPRESIÓN: Pequeños nódulos pulmonares derechos (2), indeterminados. Ateromatosis aortocoronaria. Hernia hiatal. Cirrosis hepática. Adenopatías del ligamento gastro duodenal y del hilio hepático. Colecistolitiasis.